TC de tórax
Antecedentes clínicos: Enfisema pulmonar. Nódulos pulmonares. Control. Se compara con tomografía de octubre de 2018.
Hallazgos: Tráquea y bronquios permeables. Enfisema de predominio paraseptal con leve vidrio esmerilado y retículo basal posterior sin cambios al comparar con estudio previo. No se identifican focos de condensación o nódulos sospechosos. No se observan de nódulos mayores de 4 mm. Opacidad nodular superior derecha no presenta variaciones. Superficies pleurales normales. Corazón y grandes vasos de aspecto tomográfico normal. Linfonodos hiliares y mediastínicos sin alteraciones. Cambios degenerativos de columna dorsal.
Impresión: Enfisema pulmonar y leve patrón intersticial sin cambios. No se observa nódulos pulmonares sospechosos. Pequeña opacidad nodular superior derecha sin variaciones.